Descripción de hallazgos: Árbol traqueo-bronquial principal permeable, con calcificaciones en su pared. Persiste distorsión de la arquitectura pulmonar, con bronquiectasias y bronquiolectasias por tracción de predominio en lóbulos superiores, asociado a opacidades reticulares, lineales e irregulares, sin cambios significativos. Áreas de condensación en relación a cisuras en lóbulos superiores, de leve menor tamaño que en estudio previo. Pequeños focos de vidrio esmerilado en distribución parchada en lóbulos inferiores. Material de sutura en lóbulo superior derecho. Pericardio sin alteraciones. Corazón de tamaño normal. Grandes vasos mediastínicos de trayecto y calibre normales. Ateromatosis aortocoronaria y de troncos supraaórticos calcificada, algunas placas en el origen del tronco celíaco y arteria renal izquierda. No se observa linfonodos mediastínicos mayores de 10 mm. Fractura por aplastamiento de T7, signos de espondilosis y osteocondrosis dorsal.
Impresión diagnóstica: Enfermedad pulmonar difusa fibrosante, sin caracteres tomográficos de especificidad, estable. Focos de condensación bilaterales, algunos en resolución. Resto sin variaciones significativas.